TOMOGRAFÍA COMPUTADA DE TÓRAX

HALLAZGOS:
Árbol tráqueo-bronquial principal permeable. Grandes vasos mediastínicos de trayecto y calibre normal. Aumento de atenuación en vidrio esmerilado que compromete el segmento lingular inferior y el lóbulo inferior izquierdo asociado a disminución de volumen. Derrame pleural bilateral leve a moderado Linfonodos mediastínicos aumentados de tamaño, el mayor de ellos precarinal, mide 17 mm. Cardiomegalia. Aorta con múltiples placas de ateroma calcificadas. Suturas metálicas esternales. No se observan colecciones superficiales

IMPRESIÓN:
Derrame pleural bilateral. Atelectasia parcial del lóbulo inferior izquierdo y língula. Cardiomegalia. Ateromatosis aórtica severa.